TC de tórax

Hallazgos:
Árbol traqueo-bronquial principal permeable. Pulmones adecuadamente insuflados, sin imágenes de condensación. Nódulos aplanados de 4 mm en la língula (im 187) y LII (im 187), que no han variado respecto a estudio previo. No han aparecido nuevos nódulos. Imágenes aisladas de enfisema centrolobulillar. Superficies pleurales y pericardio sin alteraciones. No se observa derrame pleural. Corazón de tamaño normal. Aorta y arteria pulmonar de calibre normal. No se observa adenopatías mediastínicas. Esqueleto torácico sin lesiones traumáticas ni infiltrativas evidentes. Reservorio subcutáneo pectoral derecho con catéter con extremo en vena cava superior.

Impresión:
Pequeños nódulos pulmonares izquierdos sin cambios respecto a estudio previo.